Informe de TC de tórax

Descripción de hallazgos:
Árbol traqueo-bronquial principal permeable. Secreciones bronquiales en tráquea y bronquio fuente izquierdo. Cánula traqueal a 38 mm de la carina. Las opacidades pulmonares bilaterales han aumentado de densidad y algunas han evolucionado a condensación en los lóbulos superiores, sin embargo tienen similar distribución y no han aparecido nuevas opacidades. La extensión del compromiso no ha variado significativamente. En los lóbulos inferiores se observa condensación de predominio en los segmentos basales de similares características que en el estudio previo. No se observan signos inflamatorios de la vía aérea distal. Aumento del derrame pleural bilateral, actualmente de leve cuantía, sin signos de loculación y con disminución de volumen pulmonar secundario. No se observa neumotórax. Corazón de tamaño normal. Calcificaciones en aorta y en las arterias coronarias. Se mantiene dilatación de la aorta ascendente de 45 mm y del tronco de la arteria pulmonar hasta 33 mm. No han aparecido linfonodos mediastínicos aumentados de tamaño. Esqueleto torácico sin lesiones de aspecto agresivas. Sonda enteral, con extremo distal en estomago, sin variaciones significativas en su posición. Se observa cambio de posición de las vías venosas, actualmente se identifica una vía venosa central de inserción periférica derecha, y otra vía venosa central yugular izquierda, ambas con extremos distales en vena cava superior. Resto del examen no ofrece nuevos hallazgos relevantes que consignar.

Impresión:
Control de neumonía con mayor densidad del vidrio esmerilado y evolución a condensación de algunas de las opacidades en vidrio esmerilado superiores. Aumento del derrame pleural bilateral, de leve cuantía. Resto sin cambios.